TOMOGRAFÍA COMPUTADA DE TÓRAX

HALLAZGOS:
Artefacto por movimiento respiratorio, que degrada la calidad de imagen. Adecuado contraste arteria pulmonar y ramas principales. No se observa defectos de llene sugerentes de trombos. Tronco arteria pulmonar de calibre normal, mide 22 mm. Cámaras cardíacas de tamaño normal, con relación VD/VI menor de 1. No se observa derrame pericárdico. Aorta torácica de calibre normal. Linfonodos mediastínicos de tamaño normal. No se observa adenopatías axilares. Vía aérea principal permeable. No se observa focos de condensación ni nódulos pulmonares sospechosos. No se observa derrame pleural. Esqueleto torácico sin lesiones destructivas.

IMPRESIÓN DIAGNÓSTICA:
Sin evidencias de tromboembolismo pulmonar.